TC de tórax

Hallazgos:
Árbol traqueo-bronquial principal permeable, con impactaciones mucosas de algunos bronquios segmentarios basales derechos. Cambios cicatriciales postquirúrgicos apicales sin variaciones. Leve aumento de tamaño de los nódulos pulmonares bilaterales, a modo de ejemplo, la masa pulmonar basal derecha actualmente mide 35 mm y antes medía 32 mm. Nódulos centrolobulillares en el segmento basal posterior del lóbulo inferior derecho, algunos de ellos con configuración en "árbol en brote". Superficies pleurales y pericardio sin alteraciones. Corazón de tamaño normal. Grandes vasos mediastínicos de calibre y trayecto conservados. No se identifica linfonodos mediastínicos aumentados de tamaño. Pequeños linfonodos paracardíacos derechos, sin cambios significativos. No se identifica lesiones óseas infiltrativas ni destructivas. Reservorio de quimioterapia en región pectoral izquierda con catéter con extremo distal en vena cava superior.

Impresión:
Signos de bronquiolitis infecciosa basal derecha. Leve aumento de tamaño de las metástasis pulmonares.